Informe de TC de tórax
Hallazgos: Adecuado contraste de la arteria pulmonar. No se observan defectos de llene en arteria pulmonar ni en sus ramas segmentarias. Tronco de la arteria pulmonar de calibre conservado. No se observan crecimientos de cavidades ventriculares, con relación entre ventrículo derecho y ventrículo izquierdo menor a 1. Árbol tráqueo-bronquial principal permeable. Grandes vasos mediastínicos de trayecto y calibre normal. Opacidad de relleno alveolar en el segmento posterior del LII, asociado a áreas en vidrio esmerilado y banda atelectásica en segmento posterior del LID. Nódulo pulmonar de 2 mm calcificado en el segmento lateral del LID. No se observa derrame pleural. No se observa linfonodos mediastínicos aumentados de tamaño. Corazón de tamaño normal. Lesiones focales hepáticas hipodensas de 1,8 cm en el segmento VII y de 0,6 cm en el segmento II, probablemente quistes simples.
Impresión: Examen negativo para TEP. Los hallazgos descritos en ambas bases pulmonares son compatibles con neumonia.